TC DE TÓRAX

ANTECEDENTES CLÍNICOS:
Obs síndrome paraneoplásico.

HALLAZGOS:
Tráquea y bronquios permeables. No se observan focos de condensación o nódulos mayores de 5 mm. Superficies pleurales normales. Aorta torácica y arteria pulmonar de calibre conservado. Corazón de tamaño normal. Linfonodos hiliares y mediastínicos sin alteraciones. Estructura ósea sin lesiones.

IMPRESIÓN DIAGNÓSTICA:
Examen sin hallazgos sugerentes de enfermedad neoplásica en el tórax.